TOMOGRAFÍA COMPUTADA DE TÓRAX

HALLAZGOS:
Tráquea permeable. Bronquio traqueal derecho para el segmento apical del lóbulo superior. Hemidiafragma derecho ascendido. Signos de lobectomia inferior derecha. Han aparecido opacidades parcheadas en vidrio esmerilado con escasos focos de relleno alveolar principalmente en LSD y LM. Además se observan opacidades reticulares y bronquiectasias por tracción en segmento correspondiente a bronquio traqueal descrito anteriormente. Opacidades nodulares en vidrio esmerilado descritos en control anterior persisten sin cambios (segmento posterior del LSD y segmento apicoposterior del LSI). No se observan otros nódulos mayores de 4mm. No se observa derrame pleural. Corazón de tamaño normal. Pericardio sin alteraciones. Tronco de la arteria pulmonar aumentado de calibre, midiendo 35 mm de diametro. Grandes vasos mediastínicos de trayecto y calibre normales. Ateromatosis calcica aortica y de subclavia izquierda. No se observan linfonodos mediastínicos aumentados de tamaño. Esqueleto torácico sin lesiones traumáticas ni infiltrativas evidentes. Nódulo mediastínico anterior, sin cambios respecto a examen previo. Material de sutura en hilio derecho.

IMPRESIÓN:
Opacidades en vidrio esmerilado y algunos pequeños focos de relleno alveolar a derecha que impresionan en el contexto de patología inflamatoria - infecciosa. Nódulos subsólidos sin cambios. Lesión quística del mediastino anterior, sin variaciones. Dilatación de arteria pulmonar. Se sugiere controlar.